Tomografía computada de tórax

Descripción de hallazgos:
Árbol traqueo-bronquial principal permeable. Parénquima pulmonar sin imágenes de condensación ni nódulos mayores de 4 mm. Pequeños nódulos calcificados bilaterales, benignos. Quistes enfisematosos pulmonares bilaterales de pared fina, el mayor a izquierda de 14 mm. Corazón de tamaño normal. No se observa derrame pericárdico. Grandes vasos mediastínicos de trayecto y calibre normales. Ateromatosis con algunas calcificaciones aisladas de la aorta y troncos supraaorticos. No se observan adenopatías mediastínicas. No se observa derrame pleural. Esqueleto torácico sin lesiones óseas destructivas.

Impresión:
Enfisema pulmonar leve. Examen sin evidencias de diseminación intratoracica de primario conocido.